INFORME DE TC DE TÓRAX
HALLAZGOS: El esófago torácico aparece dilatado y con contenido alimentario en sus dos tercios proximales, en el tercio superior se observa imagen ovalada excéntrica , de aproximadamente 15 mm de espesor, y 25 mm de largo , sugerente de hematoma, sin evidencia de sangrado activo. Hay dos imágenes redondeadas con densidad cálcica en el lumen esofágico. La arteria pulmonar es de calibre normal, sus ramas principales e intrapulmonares aparecen permeables, aorta torácica de calibre normal, con ateroma leve parietal del arco y segmento descendente. Prótesis mecánicas mitral y aórtica, y anillo de la válvula tricúspide. Caja marcapasos en pared torácica superior izquierda, electrodo con su extremo distal en la región apical del VD. Corazón globalmente aumentado de tamaño con dilatación de aurícula izquierda, sin evidencia de trombo cavitario. Leve derrame pleural bilateral con atelectasia pasiva compresiva parcial de lóbulos inferiores. Tráquea y bronquios principales permeables, secreciones ocupando parte del lumen del bronquio izquierdo y la tráquea. Parénquima pulmonar poco insuflado con bandas de atelectasia organizada en ambos campos, y opacidades periféricas en vidrio esmerilado en lóbulos superiores. Osteopenia difusa, múltiples fracturas costales, de apófisis trasversa, y ambas escápulas, con algunos signos de consolidación.
IMPRESIÓN: Hematoma esofágico sin evidencia de sangrado activo. Signos de un trastorno motor esofágico. Múltiples fracturas bilaterales. Cardiomegalia global. Derrame pleural bilateral de leve cuantía.